TC DE TÓRAX

HALLAZGOS:
Tubo traqueal a 51 mm de la carina. El cuff de observa parcialmente insuflado. Ha aparecido moderado neumotórax a derecha, loculado, con finos tabiques en su espesor de predominio en el tercio superior y que ocupa también en las cisuras. El derrame pleural a derecha ha disminuido, siendo actualmente mínimo en la base derecha. No se observa derrame a izquierda. Tubo de drenaje pleural basal derecho, con su extremo en la base derecha, adyacente a parénquima pulmonar y en relación al derrame. Los focos de condensación han ido disminuyendo en su extensión, siendo reemplazados por áreas de vidrio esmerilado actualmente. Leve derrame pericardico. Corazón de tamaño normal. Placas calcificadas coronarias. Grandes vasos mediastinicos de calibre normales. Placas calcificadas aorticas. Como variante anatómica la arteria carótida común izquierda nace desde la basa del tronco braquiocefálico. No se observan linfonodos mediastinicos mayores de 10 mm. Catéter venoso central derecho con extremo distal en vena cava superior. Sonda enteral avanzada hacia el estómago. Circulación colateral periesofágica. Tiroides aumentada de tamaño. Esqueleto torácico sin lesiones infiltrativas ni traumáticas evidentes.

IMPRESIÓN:
Neumotórax tabicado del tercio superior derecho. Mínimo derrame pleural a derecha. Focos de condensación-vidrio esmerilado de menor cuantía que en estudio previo. Leve derrame pericardico sin cambios.